Hallazgos: Árbol tráqueo-bronquial principal permeable. Pulmones adecuadamente insuflados, sin imágenes de condensación ni nódulos de aspecto sospechoso. Superficies pleurales y pericardio sin alteraciones. Corazón de tamaño normal. Grandes vasos mediastínicos de trayecto y calibre normales. Tronco de la arteria pulmonar de 25 mm de diámetro. No se observa linfonodos mediastínicos aumentados de tamaño. En región axilar izquierda, en el plano de la piel y del celular subcutáneo, se identifica la presencia de partes blandas levemente nodular. No se asocia la presencia de colecciones ni adenopatías adyacentes. Esqueleto torácico sin lesiones destructivas.
Impresión: Hallazgos en región axilar izquierda pueden corresponder a tejido mamario ectópico. Resto del estudio sin hallazgos patológicos.